Hallazgos:
Vía aérea principal permeaeble, con divertículo traqueal póstero-lateral derecho de 22 mm, sin cambios. Leve dilatación cilíndrica bibasal. Bandas atelectásicas bibasales, de mayor número a izquierda. No se observan focos de condensación. Derrame pleural izquierdo laminar. Corazón de tamaño normal. Moderado derrame pericárdico, con tenue captación de contraste en el pericardio. Calcificación valvular aórtica. Aorta ascendente protésica de este en la unión sinotubular hasta el inicio del arco aórtico, ya no siendo visible el pseudoaneurisma proximal presente en el estudio anterior. Irregularidad del contorno de la pared posterior en relación al seno no coronariano. Rodeando parcialmente a la prótesis aórtica en su trayecto se observa líquido con una distribución similar al examen preoperatorio y sin límites definidos. No se observa un realce periférico con el uso de contraste. Llama la atención la presencia de gas a este nivel, algo mayor que lo esperado, pero que podría estar presente al 9° día del post-operatorio, además que también se observan otras escasas burbujas adyacentes. Edema del tejido adiposo mediastínico circundante, plano muscular y tejido celular subcutáneo. En el inicio del arco aórtico persiste sin variaciones la disección que se extiende al tronco braquiocefálico, origen de carótida derecha y subclavia izquierda, sin compromiso de la carótida izquierda ni aorta descendente. Electrodos epicárdicos. Adenopatías paratraqueales inferiores bilaterales e hiliares derechas de hasta 14 mm, y paracardíacas derechas de 9 mm. No se observan lesiones óseas de aspecto agresivo. Alambres de esternotomía continuos, bien alineados, sin signos de dehiscencia. Tiroides levemente aumentada de tamaño. Hígado de forma y tamaño normales, con quiste de 14 mm en el segmento IVa, sin cambios. Quistes renales bilaterales de hasta 15 mm a derecha, sin variaciones. Granulomas esplénicos calcificados.

Impresión diagnóstica:
Moderado derrame pericárdico. Derrame pleural izquierdo laminar. Resto del estudio sin cambios.